Informe de TC de tórax
Hallazgos: Artefacto de movimiento limita parcialmente la evaluación de las bases pulmonares. Tráquea y bronquios principales permeables. Resolución completa de la condensación cavitada basal lateral del LID así como de los nódulos pulmonares centrolobulillares y pericisurales que comprometían todos los segmentos a derecha visibles previamente. En su lugar, han aparecido bandas parenquimatosas de aspecto fibrocicatricial que determinan leve distorsión y broquielectasias por tracción en el LID. Pequeña banda lateral en LM en igual contexto. Bula apical derecha de 18 mm sin cambios. No se observan focos de condensación ni nódulos sospechosos. Superficies pleurales sin alteraciones. Corazón de tamaño normal. Pericardio fino. Tronco de la arteria pulmonar mide 34 mm similar a estudio previo. Aorta torácica de calibre normal. Resolución completa de las adenopatías mediastínicas de aspecto necrótico. Adenopatía redonda axilar derecha de 11 mm, no visible previamente. Leve ginecomastia nodular bilateral sin cambios significativos. Esqueleto tóracico sin lesiones de aspecto agresivo.
Impresión: Sin evidencia de neumonía actual. Resolución completa del compromiso inflamatorio-infeccioso pulmonar y de las adenopatías mediastínicas visibles previamente, con cambios fibrocicatriciales en lóbulo inferior derecho secundarios. Dilatación del tronco de la arteria pulmonar de similar magnitud respecto a estudio previo. Pequeña adenopatía axilar derecha, inespecífica.